TC de tórax

Hallazgos:
Vía aérea central principal de calibre normal, sin imágenes endoluminales. Parénquima pulmonar sin focos de condensación ni nódulos sospechosos, en particular no se identifica el nódulo en el lóbulo inferior izquierdo descrito en el examen anterior. Pequeño nódulo calcificado en el LSI. Superficie pleural y pericárdica sin alteraciones. No se observa neumotórax. Grandes vasos mediastínicos de calibre y trayectos conservados. Placa de ateroma calcificadas en la aorta y en las arterias coronarias. Corazón de tamaño normal. Placas calcificadas en relación al anillo de la válvula mitral. No se observan adenopatías mediastínicas. Esqueleto óseo sin lesiones destructivas.

Impresión:
Ateromatosis aórtica y coronaria.